TC de tórax
Hallazgos: Árbol tráqueo bronquial principal permeable. No se observan focos de condensación. Nódulo sólido de 6 mm (imagen 77) en el segmento superior del LID. Nódulo sólido subpleural de 3 mm en el segmento anterior del LSI (42 mm) y de 5 mm en el LII (imagen 83). Superficie pleural y pericardio sin alteraciones. Corazón de tamaño normal. Vasos mediastínicos de calibre y trayecto normal. No se observan linfonodos mediastínicos aumentados de tamaño ni derrame pleural. Esqueleto torácico sin lesiones destructivas. Linfonodo de 9 mm de diámetro en el ligamento gastrohepático Nódulo suprarrenal izquierdo de 13 mm.
Impresión: Nódulos pulmonares bilaterales, de aspecto indeterminado. Nódulo suprarrenal izquierdo.